TC de tórax

Hallazgos:
Árbol traqueo-bronquial principal permeable. Engrosamiento difuso de las paredes bronquiales. Pulmones adecuadamente insuflados, no se observa imágenes de condensación. Nódulo de 4 mm en la cisura menor, con aspecto de linfonodo intraparenquimatoso (imagen 159), sin cambios. No se observa nódulos sospechosos. Mínimo enfisema pulmonar paraseptal. Superficies pleurales y pericardio sin alteraciones. Corazón de tamaño normal. Grandes vasos mediastínicos de trayecto y calibre normales. No se observa linfonodos mediastínicos aumentados de tamaño. Esqueleto torácico sin lesiones traumáticas ni infiltrativas evidentes.

Impresión:
Mínimo enfisema pulmonar. Resto del examen sin hallazgos de significado patológico específico.